INFORME DE TC DE TÓRAX

DESCRIPCIÓN DE HALLAZGOS:
Cambios post quirúrgicos de metastasectomía en ambos campos pulmonares, con suturas metálicas y bandas lineales densas intraparenquimatosas, de aspecto cicatricial. Los nódulos de mayor tamaño descritos en estudios previos actualmente ya no son evidentes. Imagen de aspecto quístico de 28 mm en el lóbulo medio, de aspecto residual. Se observan nódulos en el parénquima pulmonar, a mencionar: - Lóbulo inferior derecho: o Nódulo sólido de 3 mm (imagen 172), no presente en estudio previo. o Nódulo sólido de 11 mm (imagen 221), versus 5 mm en estudio previo. o Nódulo sólido de 4 mm (imagen 223), no presente en estudio previo o Nódulo sólido de 4 mm (imagen 189), versus 3 mm en estudio previo. - Lóbulo superior izquierdo: o Nódulo sólido de 4 mm (imagen 52), no presente en estudio previo. No se observan focos de condensación ni derrame pleural. Corazón de tamaño normal. Pericardio sin alteraciones. Grandes vasos mediastínicos de trayecto y calibre conservado. Reservorio de quimioterapia sobreproyectado en región pectoral izquierda, cuyo extremo distal se ubica en aurícula derecha. No se observan linfonodos mediastínicos mayores a 10 mm. No se observan lesiones óseas traumáticas ni destructivas. Tiroides de tamaño normal con nódulo hipodenso en lóbulo tiroideo derecho, sin cambios.

IMPRESIÓN:
Cambios post quirúrgicos de metastasectomia en ambos campos pulmonares. Nódulos pulmonares bilaterales, algunos de reciente aparición y dos en el lóbulo inferior derecho de mayor tamaño que en estudio previo disponible de Abril de 2016.